HALLAZGOS: Árbol traqueobronquial principal permeable, con alguna secreciones en el lumen de la tráquea y bronquios fuentes. Persiste atenuación en mosaico en lóbulo medio, con disminución del calibre de los vasos en las áreas de menor densidad, similar a estudio previo. No se observa nódulos sospechosos. Condensación y atelectasia parcial de los segmentos basales los lóbulos inferiores. Atelectasias subsegmentarias en LSD. Derrame pleural laminar bilateral. Pericardio sin alteraciones. Grandes vasos mediastínicos de calibre y trayecto normales. Ateromatosis cálcica aortica y de vasos supra aórticos. Linfonodo subcarinal de 11 mm el eje menor. Linfonodos cervicales inferiores izquierdos de hasta 15 mm. Reservorio subcutáneo pectoral derecho con catéter venoso central yugular derecho con extremo distal en aurícula derecha. Pequeña hernia hiatal por deslizamiento. Leve disminución de altura de la plataforma superior de L1. Alteración difusa de la densidad ósea de predominio osteolítico. Fracturas costales posteriores derechas.
IMPRESIÓN: Condensación y atelectasia bibasales. Derrame plerual laminar bilateral. Atenuación en vidrio esmerilado en LM, que podría corresponder a patología de vía aérea (bronquiolitis constrictiva). Adenopatías cervicales inferiores izquierdas. Ateromatosis cálcica aórtica y de vasos supra aórticos. Alteración ósea difusa de aspecto secundario.